TOMOGRAFÍA COMPUTADA DE TÓRAX

DESCRIPCIÓN DE HALLAZGOS:
Árbol traqueobronquial principal permeable. Pulmones adecuadamente insuflados, sin imágenes de condensación. No se observa nódulos pulmonares de carácter sospechoso. Nódulos poligonales con aspecto de linfonodos intrapulmonares língula y LII (imágenes 253 y 301). No se observa derrame pleural ni pericárdico. Corazón de tamaño normal. Grandes vasos mediastínicos de calibre normal. Dilatación de arterias bronquiales hasta 3,5 mm a derecha. No se observan linfonodos aumentados de tamaño. Esqueleto torácico sin lesiones de aspecto agresivo. Acentuados cambios degenerativos en columna cervical baja.

IMPRESIÓN:
Dilatación de arterias bronquiales.